Informe de TC de tórax
Hallazgos: Vía aérea principal permeable. Enfisema centroacinar bilateral leve. Pequeños nódulos pulmonares bilaterales menores de 4 mm, algunos calcificados, estables en tamaño. No se observa derrame pleural. Grandes vasos mediastínicos de trayecto y calibre conservado. Corazón de tamaño normal. Pericardio fino. Linfonodo paratraqueal inferior izquierdo de 12 mm, también sin cambios significativos. Catéter central izquierdo con extremo distal en vena cava superior. Esqueleto torácico sin lesiones destructivas
Impresión: Pequeños nódulos pulmonares estables en tamaño. Escaso enfisema centroacinar.